Descripción de hallazgos: Árbol traqueo-bronquial principal permeable. Atelectasia cicatricial del segmento superior del lóbulo inferior izquierdo asociada a bronquiectasias. Enfisema pulmonar. Quistes de espacio aéreo en pulmón izquierdo. Bula de 3 cm en relación a cisura mayor izquierda. Nódulos sólidos de 8 y 10 mm, en segmento lingular inferior (imagen 113 y 122, serie 1), sin cambios. Nódulos sólidos de bordes mal definidos, ambos de 8 mm, en segmento superior del lóbulo inferior derecho (imagen 80 y 83, serie 1), sin cambios. No se observan imágenes de condensación. Leve engrosamiento pleural apical bilateral de aspecto residual. Leve cantidad de líquido pericárdico. Corazón de tamaño normal. Grandes vasos mediastínicos de trayecto y calibre normales. Dilatación de arteria bronquial izquierda. No se observan linfonodos mediastínicos aumentados de tamaño. Pequeña hernia de hiatal. Tiroides sin alteraciones. Esqueleto torácico sin lesiones traumáticas ni infiltrativas evidentes. Espondilosis dorsal. Reservorio de quimioterapia en tercio superior de pared torácica derecha con extremo distal en vena braquiocefálica izquierda.
Impresión diagnóstica: Nódulos pulmonares sin cambios significativos con respecto a examen previo.